DESCRIPCIÓN DE HALLAZGOS: Tráquea y bronquios permeables, de calibre conservado. Signos de edema pulmonar intersticial caracterizado por engrosamiento difuso de septos interlobulillares, de paredes bronquiales, de las cisuras y focos de vidrio esmerilado centrolobulilllar. Derrame pleural bilateral leve, mayor la derecha, sin signos de tabicación. La lesión cavitada del LII se observa de menor tamaño, mide 8 mm de diámetro. Foco de condensación en el lóbulo inferior derecho que compromete los segmentos basales, sin focos de necrosis. Bandas atelectásicas basales izquierdas. Grandes vasos del mediastino de trayecto y calibre conservado. Corazón prominente en la cavidad izquierda. Leve derrame pericárdico levemente mayor que en el estudio previo, con bolsillo posterior de hasta 10 mm de grosor. Linfonodos subcarinales levemente aumentados de tamaño. Leve aumento de densidad del tejido adiposo del mediastino. Linfonodos cervicales inferiores prominentes. Signos de trombosis del tronco venoso braquiocefálico izquierdo.
IMPRESIÓN: Foco de condensación en el LID. Disminución de tamaño de la lesión cavitada en el LII. Signos de edema pulmonar intersticial. Derrame pleural y pericárdico.